TC de tórax

Hallazgos:
Tráquea y bronquios principales permeables. Reexpansión parcial del pulmón izquierdo, identificándose algunos focos de relleno alveolar peribroncovasculares en LSD. Foco de condensación nodular de aproximadamente 40 mm en el lóbulo superior derecho, en situación parahiliar que realza en forma heterogénea tras la administración del medio de contraste, con centro hipodenso. La lesión desplaza parcialmente los vasos y bronquios adyacentes y presenta estrecha relación con la pleural mediastínica. Extenso derrame pleural izquierdo de significativa menor cuantía respecto a estudio previo, con tubo multipropósito en la base. La pleura se encuentra engrosada y con realce en forma difusa, con áreas nodulares en la región basal. No se identifica nódulos pulmonares de aspecto sospechoso. Pericardio sin alteraciones, en particular, no se identifica derrame pericárdico. Corazón de tamaño normal. Ateromatosis cálcica de arterias coronarias. Grandes vasos mediastínicos permeables, de trayecto y calibre normales. Calcificaciones parietales aórticas y de troncos supraaórticos. Linfonodo paracardíaco izquierdo de 6 mm. No se observa adenopatías hiliares ni axilares. Esqueleto sin lesiones infiltrativas.

Impresión:
Extenso derrame pleural izquierdo con caracteres de exudado. El engrosamiento pleural asociado pudiera ser origen neoplásico. Condensación nodular de lóbulo superior izquierdo, que puede corresponder a neumonía o neoplasia. Resto sin cambios.